Tomografía computada de tórax
Descripción de hallazgos: Árbol traqueo bronquial principal permeable. Algunas bronquiectasias cilíndricas en lóbulos inferiores. Leve enfisema paraseptal y trazas de enfisema centrilobulillar. Bandas atelectásicas en el segmento basal anteromedial del lóbulo inferior izquierdo y bandas parenquimatosas subpleurales bibasales. Nódulo pulmonar bilobulado sólido de 6 mm en lóbulo medio (imagen 149). No se observa focos de condensación. Placas pleurales calcificadas bilaterales de hasta 6 mm de espesor, comprometen las regiones posteromediales de los lóbulos inferiores. No se observa derrame pleural. No se observa derrame pericárdico. Corazón de tamaño normal. Calcificación del anillo mitral. Grandes vasos mediastínicos de trayecto y calibre normales. Calcificaciones en coronarias de aorta. Linfonodos supraclaviculares y axilares bilaterales aumentados de tamaño hasta 25 mm en el eje mayor, así como paratraqueales superiores e inferiores derechos de hasta 11 mm en el eje menor. Cambios degenerativos de la columna dorsal. Sin lesiones óseas de carácter agresivo. Nódulo que compromete los planos cutáneo y subcutáneo de la región paraesternal superior izquierda, de 15 mm, bien delimitado, de baja densidad. En relación a la pared torácica izquierda, profundo a la escápula izquierda, se observa una masa ovalada sólida con centro hipodenso, de aproximadamente 6,3 x 2,5 cm, no se observa alteración del plano óseo subyacente, presenta un fino plano de clivaje adiposo con la musculatura subescapular.
Impresión: Linfoadenopatías supraclaviculares y axilares bilaterales y mediastínicas derechas, que podrían estar en contexto de enfermedad de base. Nódulo pulmonar del lóbulo medio, de naturaleza indeterminada. Masa profunda de la pared torácica izquierda, de naturaleza indeterminada, que se sugiere caracterizar con RM. Escasas bronquiectasias bibasales. Enfisema pulmonar. Placas pleurales calcificadas. Calcificaciones aortocoronarias. Nódulo superficial paraesternal izquierdo, inespecífico.